Informe de TC de tórax

Hallazgos:
Árbol traqueo-bronquial principal permeable. Pulmones bien insuflados, sin imágenes de condensación. Persiste sin variaciones pequeño nódulo de 3 mm en el segmento anterior del LSD. Superficies pleurales y pericardio sin alteraciones. Corazón de tamaño normal. Grandes vasos mediastínicos de trayecto y calibre normales. No se observan linfonodos mediastínicos aumentados de tamaño. Mediastino anterior ocupado por remanente tímico, sin variaciones significativas respecto a examen previo. Esqueleto torácico sin alteraciones significativas.

Impresión diagnóstica:
Pequeño nódulo pulmonar del LSD, de aspecto benigno, sin cambios respecto a examen previo.